Informe de TC de tórax

Descripción de hallazgos:
Vía aérea principal permeable. Secreciones traqueales. Engrosamiento bronquial difuso. No se observa focos de condensación. Algunos nódulos sólidos pulmonares bilaterales de distribución aleatoria, el más grande de 8 mm - 230 mL en segmento superior del lóbulo inferior derecho (imagen 157). Enfisema centrolobulillar confluente y paraseptal sustancial. Tenue vidrio esmerilado periférico bibasal, con leve respeto subpleural, sin bronquiolectasias por tracción ni panal. Superficies pleurales y pericardio sin alteraciones. Grandes vasos mediastínicos de calibre conservado. Placas de ateroma no calcificadas parietales aórticas y en el origen de los troncos supraaórticos. Corazón de tamaño normal. No se observan linfonodos mayores de 10 mm. No se observa lesiones óseas destructivas en el esqueleto torácico. Pequeños nódulos hipodensos tiroideos derechos. Hernias diafragmáticas posteriores bilaterales con contenido adiposo.

Impresión:
Nódulos pulmonares bilaterales múltiples, se sugiere controlar en tres a seis meses. Enfisema pulmonar y vidrio esmerilado bibasal, que puede corresponder a neumonía intersticial descamativa (DIP) en relación con hábito tabáquico. Ateromatosis aórtica. Pequeños nódulos tiroideos derechos.